Tomografía computada de tórax
Hallazgos: Examen técnicamente adecuado, con buena opacificación de la arteria pulmonar y sus ramas. No se observan defectos de llene en el árbol arterial pulmonar compatibles con trombos. Se observa disminución de calibre de la rama para el lóbulo superior derecho ya presente en estudios previos, sin signos sugerentes de trombosis antigua. Tronco de la arteria pulmonar de 32 mm de diámetro. Aorta elongada, con calcificaciones a nivel del cayado aórtico. Aumento del tamaño cardiaco a expensas de aumento de volumen del ventrículo derecho, con relación VD/VI < 1. Grandes vasos mediastínicos sin alteraciones. Multiples adenopatías cervicales inferiores, periesofágicas y pretraqueales, hasta 14 mm. Superficies pleurales y pericardio sin cambios significativos respecto a estudio previo. Árbol traqueo-bronquial principal permeable, con dos divertículos traqueales, sin cambios Los cambios de aspecto secuelar del parénquima pulmonar no presenta cambios significativos respecto a estudio previo. Reservorio de quimioterapia subpectoral derecho, con su extremo distal a nivel de vena cava superior. Esqueleto torácico sin lesiones traumáticas ni infiltrativas evidentes.
Impresión: Examen sin evidencias de tromboembolismo pulmonar agudo. Signos de hipertensión pulmonar. Enfermedad pulmonar difusa, sin cambios respecto a estudio previo Adenopatías mediastínicas, inespecíficas, ya presentes en estudios previos, sin cambios..